Informe de TC de tórax
Hallazgos: Árbol traqueo-bronquial principal permeable. Pulmones sin imágenes de condensación ni nódulos sospechosos. Áreas de retículo subpleural derechas, que impresionan en relación a osteofitos y cambios degenerativos costovertebrales. No se observa derrame pleural ni pericárdico. Corazón de tamaño normal. Grandes vasos mediastínicos de trayecto y calibre normales. Ateromatosis aortocoronaria. No se observa linfonodos mediastínicos a un mayores de 10 mm. Esqueleto torácico sin lesiones traumáticas ni destructivas. Cambios degenerativos de la columna dorsal.
Impresión: Examen sin evidencia de diseminación torácica. Ateromatosis aortocoronaria.